INFORME DE TC DE TÓRAX
HALLAZGOS: Examen con artefacto de movimiento. Vía aérea principal permeable, con tubo orotraqueal a 35 mm de la carina. Condensaciones multifocales, algunos nodulares en ápices pulmonares, língula y en el lóbulo medio, este último es el de mayor tamaño. Han disminuido las atelectasias de los lóbulos inferiores. Nódulo pulmonar lingular inferior, mide 12 mm. Enfisema centrolobulillar y paraseptal. Leve disminución del derrame pleural bilateral mayor a derecha. Cateter de drenaje pleural derecho el que ingresa por cara latero-posterior y con extremo distal en cara postero-basal. Corazón de tamaño aumentado. Pericardio sin alteraciones. Disección desde la aorta ascendente hasta las iliacas y aneurisma lateral del arco aórtico, sin cambios. Dilatación del tronco de la arteria pulmonar, mide 34 mm. Trombosis del tronco-braquicefálico izquierdo que se inicia en venas yugular externa y subclavia izquierdo, sin cambios. Linfonodos paratraqueales inferiores izquierdos y subcarinales, de hasta 14 mm, sin cambios. Catéter venoso yugular derecho, con extremo distal en vena cava superior. Sonda enteral enhebrando el esófago con extremo distal intraabdominal. Alambres de esternotomía continuos. Hiperlordosis y cambios degenerativos de columna lumbar. No se observan lesiones traumáticas ni destructivas en el esqueleto torácico.
IMPRESIÓN DIAGNÓSTICA: Focos de condensación bilateral de reciente aparición, de probable origen infeccioso. Nódulo pulmonar lingular inferior. Leve disminución del derrame pleural y de las atelectasias basales bilaterales. Adenopatías mediastínicas sin cambios. Disección aórtica Stanford A y aneurisma sacular del arco aórtico, sin cambios.